Hallazgos:
Secreciones en tráquea. Tubo traqueal bien posicionado. Han disminuido significativamente de densidad las imágenes de ocupación del espacio aéreo que comprometen los segmentos apical y anterior del LSD y el LM, correspondiendo actualmente a opacidades en vidrio esmerilado y algunas de relleno alveolar. Persisten los focos de condensación de los lóbulos inferiores, de discreto menor tamaño. Atelectasia parcial del lóbulo inferior derecho, con repermeabilización parcial de sus bronquios segmentarios. Enfisema sin cambios. Leve derrame pleural derecho, que ha disminuido. Corazón de tamaño normal. Pericardio sin alteraciones. Grandes vasos mediastínicos de trayecto y calibre conservados. Adenopatías en mediastino sin cambios. Sonda enteral con extremo distal infradiafragmático. Resto del estudio sin nuevos hallazgos.

Impresión:
Significativa disminución de densidad de las opacidades pulmonares que comprometen los lóbulos superior derecho y lóbulo medio. Los focos de condensación en LLII, persisten de leve menor tamaño. Atelectasia parcial del lóbulo inferior derecho. Derrame pleural derecho leve, de menor cuantía. Restos sin cambios significativos.